Hallazgos:
Adecuada opacificación de la arteria pulmonar y sus ramas, sin identificarse defectos de llenado. Tronco pulmonar mide 26 mm de diámetro. Dilatación de la aurícula izquierda. Adecuada relación ventricular. No se observa derrame pericárdico. Leve dilatación de la aorta ascendente, de hasta 41 mm. Placas ateromatosas aórticas y supra aórticas. Tráquea y bronquios principales permeables. Escasas secreciones traqueales. Traqueocele y bronquioceles a izquierda de hasta 12 mm. Significativo aumento de extensión y densidad de los focos neumónicos bilaterales que comprometen todos los lóbulos pulmonares, con predominio actual de focos de condensación principalmente en los lóbulos inferiores. Derrame pleural laminar a derecha. No se observan linfonodos aumentados de tamaño. Esqueleto torácico sin lesiones de aspecto agresivo. Secuelas de fracturas del quinto al octavo arcos costales izquierdos. Quistes renales sin cambios.

Impresión:
Sin evidencia de tromboembolismo pulmonar. Aumento de extensión y del componente condensante de la neumonía multifocal. Derrame pleural laminar derecho. Dilatación de la aurícula izquierda y de la aorta ascendente. Ateromatosis aórtica y supraaórtica.